Descripción de hallazgos: Árbol traqueo entre principal permeable. No se identifica foco de condensación. Dos pequeños nódulos de 2 mm en segmento apical de lóbulo superior derecho (imagen 66 y 95), sin cambios. No se identifica derrame pleural ni pericárdico. Grandes vasos mediastínicos de trayecto y calibre normales. Catéter de quimioterapia con reservorio subcutáneo pectoral izquierdo y extremo distal en vena innominada. Corazón de tamaño normal. Han aparecido adenopatías cervicales, periaórticas inferiores, retrocrurales izquierdas inferiores y paracardíacas anterior e inferior izquierda de 13 y 12 mm mm de diámetro menor. No se aprecian lesiones óseas traumáticas ni destructivas torácicas.
Impresión diagnóstica: Aparición de numerosas adenopatías mediastínicas y cervicales. Pequeños nódulos en el segmento apical de lóbulo superior derecho, de aspecto indeterminado.